HALLAZGOS: Árbol tráqueo bronquial principal permeable. Opacidades micronodulares intra lobulillares, ubicados principalmente en los lóbulos inferiores y lóbulo medio, sin cambios significativos respecto a examen previo. No se observan imágenes de condensación. Superficies pleurales y pericardio sin alteraciones. Corazón de tamaño normal. Grandes vasos mediastínicos de calibre y trayecto conservados. No se observan linfonodos aumentados de tamaño en el mediastino. Esqueleto torácico sin lesiones destructivas. Parénquima tiroideo de aspecto heterogéneo. Riñones disminuidos de tamaño.
IMPRESIÓN: No hay opacidades pulmonares nuevas atribuibles a hemorragia alveolar actual. Patrón micronodular de predominio en lóbulos inferiores, estable, sugerente de hemosiderosis pulmonar. Atrofia renal bilateral.